Hallazgos: Raíz aórtica de morfología tricúspide, con diámetro de 27 mm en los senos. Arterias coronarias de origen y trayecto convencional, permeables y sin lesiones aneurismáticas en segmentos evaluables. Aorta ascendente sin alteraciones parietales, de calibre normal. Arco aórtico a izquierda, secuencia de origen convencional de troncos supraaórticos, los que no presentan alteraciones parietales. Aorta descendente torácica de calibre normal. Arteria pulmonar y sus ramas centrales permeables, de calibre conservado. Venas pulmonares sin alteraciones. Corazón de tamaño global conservado. No hay adenopatías hiliares ni mediastínicas. Tráquea y bronquios principales permeables, parénquima pulmonar adecuadamente insuflado, sin imágenes de condensación. Elementos de osteosíntesis vertebral dorsal baja.
Impresión: Sin hallazgos de significado patológico específico.